Descripción de hallazgos:
Artefacto de movimiento. Aorta torácica permeable de calibre conservado. Tronco de la arteria pulmonar mide 24 mm. Aumento de tamaño del ventrículo derecho, con una relación VD - VI mayor a 1. No se observa derrame pericárdico. Linfonodos mediastínicos e hiliares de tamaño normal. Vía aérea principal permeable. No se observa focos de condensación, derrame pleural ni neumotórax.

Impresión:
Aumento de tamaño del ventrículo derecho.